TC de tórax

Hallazgos:
Tráquea y bronquios principales permeables. Areas de fibrosis cortical y disminución de volumen en la periferia del lóbulo inferior derecho en relación a sitio de resección. No observo nódulos pulmonares sospechosos, ni masas pulmonares. Corazón y vasos del mediastino de calibre y trayecto conservado, no observo adenopatías mediastínicas. Cambios por una extensa resección de pared torácica inferior derecha, observando engrosamiento de partes blandas de la pared especialmente en el aspecto anterior de la osteotomía del arco lateral de la décima costilla, que es de leve mayor cuantía con respecto al examen previo. No observo otras lesiones sospechosas.

Impresión diagnóstica:
Engrosamiento con densidad de partes blandas en el aspecto posterior del borde quirúrgico, levemente más evidente que en estudio previo, y que podría corresponder tanto a recidiva local como a fibrosis “exuberante” , eventualmente complementar estudio con PET.